TC de tórax

Hallazgos:
Árbol traqueobronquial principal permeable. Tubo traqueal con extremo distal a 13 mm de la carina. Secreciones traqueales bajas. Divertículo traqueal posterolateral derecho de contenido hidroaereo. Respecto a la tomografía previa las opacidades pulmonares han disminuido la extensión y densidad, actualmente corresponden a vidrio esmerilado, pequeños focos de consolidación retráctil, densidades lineales perilobulillares y bandas parenquimatosas que predominan en los lóbulos inferiores, asociadas a distorsión de la arquitectura pulmonar. En lóbulo medio y língula hay nuevas opacidades en vidrio esmerilado. No se observa derrame pleural. Corazón de tamaño normal, pericardio sin alteraciones. Grandes vasos mediastínicos de calibre normal, tronco de la arteria pulmonar mide 27 mm. Catéter venoso yugular derecho con extremo distal en vena cava superior y catéter venoso subclavio izquierdo con extremo distal en aurícula derecha. Linfonodos mediastínicos de menor tamaño.

Impresión diagnóstica:
Neumonía multifocal, en general muestra disminución de opacidades pulmonares y signos de organización respecto a estudio previo. Se han agregado opacidades en vidrio esmerilado en lóbulo medio y língula.